Informe de TC de tórax

Hallazgos:
Examen limitado por movimiento. Árbol traqueo-bronquial principal permeable. Leve engrosamiento bronquial. Pulmones sin imágenes de condensación. Nódulo de 5 mm de diametro calciicado en forma difusa en segmento lateral del lóbulo medio, de aspecto benigno. Nódulo en cisura mayor izquierda, segmento apical, que puede corresponder a un linfonodo. Banda parenquimatosa de aspecto cicatricial, en segmento apical izquierdo, con zona nodular de hasta 6 mm de diámetro en su espesor. Opacidad en aspecto lateral del receso costofrénico izquierdo de aspecto adherencial. Superficies pleurales y pericardio sin alteraciones. Atelectasias subsegmentarias basales izquierdas. Corazón de tamaño normal. Tronco de la arteria pulmonar de 31 mm. Calcificaciones parietales aórticas, de troncos supraaórticos y arterias coronarias. Linfonodo paratraqueal inferior dercho calcificado. No se observan linfonodos mediastínicos aumentados de tamaño. Nódulos tiroideos hipodensos bilaterales de hasta 5 mm de diámetro. Esqueleto torácico sin lesiones traumáticas ni infiltrativas evidentes. Cambios degenerativos de la columna dorsal.

Impresión diagnóstica:
Bandas atelectásicas subsegmentarias basales izquierdas. Cicatriz apical izquierda. Pequeños nódulos tiroideos. Aterosclerosis aórtica y coronaria.